TC de tórax
Hallazgos: Pulmones regularmente insuflados. Árbol traqueo bronquial principal permeable. Tubo endotraqueal a 4 cm. de carina. Condensación subsegmentaria posterior de ambos lóbulos inferiores. Tenue engrosamiento de intersticio periférico de predominio en lóbulos superiores. No se observa derramen pleural ni neumotórax Aorta torácica, de trayecto y calibre habitual. Corazón de forma y tamaño normales. No se observa derrame pericardico. No se identifican adenopatías mediastínicas. Extensa masa axilar-pectoral derecha, que impresiona corresponder a adenopatía axilar, mide 51 x 39 mm., sin colecciones liquidas.
Impresión: Masa axilar-pectoral derecha, que impresiona corresponder a extensa adenopatía. Condensación subsegmentaria bibasal. Algunos signos de edema intersticial en lóbulos superiores bilateral.